Tomografía computada de tórax

Descripción de hallazgos:
Aorta torácica de trayecto conservados en todos sus segmentos. Persiste dilatación difusa de la porción tubular de la aorta ascendente, con un diámetro mayor de hasta 45 mm, medido a nivel de la arteria pulmonar sin cambios significativos respecto al estudio previo. Persiste sin variación un leve engrosamiento en pared posterior de la aorta ascendente distal sugerente de trombo mural organizado. Pequeña ateromatosis parietal calcica del arco aortico. Como variante anatómica se aprecia el origen de la arteria vertebral izquierda, del arco aortico y los grandes vasos supraorticos, no presentan alteraciones en sus porciones visibles. Persiste leve engrosamiento y calcificación de los velos de la válvula aortica, la que presente una configuración tricúspide. Medidas de la aorta: Segmento Medida (mm) Anillo valvular aórtico 26 x 21 Porción sinusal 44 x 44 x 41 Unión sino-tubular 41 Corazón de tamaño normal. No se observa derrame pericardico. Linfonodos mediastínicos de tamaño normal. Superficies pleurales sin alteraciones. Árbol traqueo-bronquial principal permeable. Pulmones adecuadamente insuflados, sin imágenes de condensación ni nódulos. Pequeñas bandas atelectásicas subsegmentarias basales derechas. Esqueleto torácico sin lesiones. Se observan dos quistes renales de aspecto simple a derecha y a izquierda, de hasta 17 mm. Quistes hepáticos, de aspecto simple, de hasta 7 mm.

Impresión:
Persiste dilatación de la aorta ascendente, sin cambios significativos respecto al estudio previo. Dilatación de la raíz aortica, sin cambios significativos. Quistes renales bilaterales, Bosniak I. Quistes hepáticos, de aspecto simple. Resto sin cambios respecto al estudio previo.